INFORME DE TC DE TÓRAX

DESCRIPCIÓN DE HALLAZGOS:
Árbol tráqueo-bronquial principal permeable. Engrosamiento de las paredes bronquiales bilateral, con predominio central. Extenso enfisema pulmonar paraseptal y centrolobulillar. Opacidades en vidrio esmerilado que comprometen prácticamente todo el lóbulo superior derecho. Focos de condensación periféricos en el segmento lateral del lóbulo medio y segmentos basales posteriores de los lóbulos inferiores. Opacidades en vidrio esmerilado periféricas en lóbulo medio, língula y lóbulo inferior derecho. Opacidades en vidrio esmerilado asociadas a densidades reticulares y bronquiolectasias por tracción de predominio periférico en los segmentos basales de los lóbulos inferiores. Densidades nodulares centrolobulillares periféricas en língula inferior y lóbulo inferior izquierdo, algunas con distribución de “árbol en brote”. No se identifican nódulos pulmonares sospechosos. No se observa derrame pleural. No se observa linfonodos mediastínicos aumentados de tamaño. Corazón de tamaño normal. Calcificaciones del plano valvular aórtico. Grandes vasos mediastínicos de trayecto y calibre normal. Calcificaciones de la pared aórtica, de troncos supraaórticos y de arterias coronarias

IMPRESIÓN:
Enfisema pulmonar asociado a fibrosis. Pequeños focos de condensación del lóbulo medio y lóbulos inferiores. Opacidades en vidrio esmerilado bilaterales y densidades nodulares centrolobulillares izquierdas, de origen posiblemente inflamatorio-infeccioso. Ateromatosis cálcica de troncos supraaórticos y aortocoronaria.